Tomografía computada de tórax
Hallazgos: Vía aérea permeable. Dilatación bronquial asociada a tapones mucosos y bandas parenquimatosas en lóbulo medio y língula inferior, sin cambios. Dilatación bronquial leve en resto de lóbulos, también acompañada por tapones mucosos. Nódulos pulmonares sólidos no presentan aumento de tamaño en este control. No se observan focos de condensación. Leve enfisema centrolobulillar y enfisema paraseptal sustancial, estable. No se observa derrame pleural ni pericárdico. Corazón de tamaño normal. Aneurisma sacular del ligamento arterioso, parcialmente calcificado, sin cambios. Ateromatosis aórtica. Restantes grandes vasos mediastínicos permeables y de calibre conservado. Signos de trombosis crónica de vena yugular derecha, sin cambios. Reservorio de quimioterapia pectoral derecho, con extremo de catéter en vena cava superior. Linfonodos mediastínicos de tamaño normal. Esofagoyeyuno anastomosis amplia, sin aparición de masas yuxtanastomóticas. Esqueleto torácico sin lesiones de aspecto agresivo.
Impresión: Control de cáncer gástrico, con estabilidad de implantes pulmonares secundarios.. Enfisema pulmonar, estable. Resto del estudio sin cambios significativos.